TC de tórax

Descripción de hallazgos:
Examen técnicamente adecuado, con buena opacificación de la arteria pulmonar y sus ramas. No se observan defectos de llene en el árbol arterial pulmonar compatibles con trombos. Tronco de la arteria pulmonar de 26 mm de diámetro. Cámaras cardiacas de tamaño conservado, con relación VD/VI < 1. Pericardio sin alteraciones. Grandes vasos mediastínicos sin alteraciones. Algunos linfonodos mediastínicos menores a 10 mm. No se observa derrame pleural. Tráquea y bronquios principales permeables. No se observan focos de condensación ni nódulos pulmonares sospechosos. Lesión focal con densidad grasa en cuerpo vertebral de T9 con características de hemangioma.

Impresión:
Examen sin evidencias de tromboembolismo pulmonar.